TC de tórax
Descripción de hallazgos: Traquea y bronquios principales permeables, de calibre conservado. Ascenso del hemidiafragma derecho. No se observan focos de condensación. Estabilidad de los pequeños nódulos pulmonares derechos descritos en estudios previos. Fenómenos atelectásicos bibasales. Superficies pleurales y del pericardio sin alteraciones. Corazón de tamaño conservado. Grandes vasos mediastínicos de calibre y trayecto conservado. Placas de ateroma mixtas aórticas y en la arteria subclavia izquierda, sin cambios. No se observan linfonodos mediastínicos aumentados de tamaño. Imágenes escleróticas del 6º arco costal derecho y 4º izquierdo, sin variaciones respecto a estudios previos. No se observan otras lesiones escleróticas o destructivas en el esqueleto óseo torácico.
Impresión: Estabilidad de los pequeños nódulos pulmonares derechos. Ateromatosis aórtica y de troncos supraaórticos.